TC de tórax
Descripción de hallazgos: Vía aérea principal permeable. Leve engrosamiento difuso de las paredes bronquiales. No se observa focos de condensación ni nódulos de carácter sospechoso. Vidrio esmerilado difuso parcheado pulmonar bilateral, de predominio basal, principalmente peribroncovascular, no se observa bronquiectasias por tracción ni panalización,que ya estaba presente en examen de 2017. Discreto engrosamiento septal liso pulmonar bilateral. No se observa derrame pleural. Aumento de calibre del tronco de la arteria pulmonar, mide 40 mm. Calcificaciones parietales aórticas y en troncos supraaórticos. Corazón aumentado de tamaño, por dilatación de las aurículas y del VI. Mínimo derrame pericárdico. Extensas calcificaciones en arterias coronarias, stent en arterias coronarias derecha y circunfleja. Linfonodos mediastínicos prevasculares, paratraqueales inferiores derechos y subaórticos levemente aumentados de tamaño hasta 12 mm. Sin lesiones óseas de carácter agresivo. Algunos divertículos en la porción visible del colon, sin signos de complicación.
Impresión: Enfermedad pulmonar difusa no fibrosante, con predominio de vidrio esmerilado, estable. Entre los diagnósticos diferenciales considerar neumonitis por hipersensibilidad y enfermedad colágeno vascular. Algunos signos de edema pulmonar. Cardiomegalia. Signos de hipertensión pulmonar. Mínimo derrame pericárdico. Ateromatosis aortocoronaria. Adenopatías mediastínicas.